Hallazgos:
Tubo traqueal bien situado. Moderado derrame pleural bilateral. Condensación y atelectasia en los lóbulos inferiores, asociado al derrame. Leve engrosamiento bronquial, de septos interlobulillares y de las cisuras, que sugiere edema pulmonar. Grandes vasos mediastínicos de trayecto y calibre conservado. Corazón aumentado de tamaño a expensas de las cavidades izquierdas. Catéter venoso con extremo en vena cava superior. Catéter de Swan Ganz en arteria pulmonar para el lóbulo inferior derecho. No se observa derrame pericárdico. Linfonodos mediastínicos de tamaño normal. Balón de contrapulsación aórtico bien posicionado.

Impresión:
Moderado derrame pleural bilateral. Atelectasia y condensación en lóbulos inferiores asociado al derrame. Signos de edema intersticial. Cardiomegalia.